Tomografía computada de tórax

Hallazgos:
Vía aérea central permeable. Grandes vasos mediastínicos de trayecto y calibre normales. Ateromatosis aórtica y de vasos supraaórticos sin variaciones Retículo subpleural asociado a bronquielectasias por tracción en ambos lóbulos inferiores, sin variaciones significativas. Bandas densas de aspecto residual en ambos ápices y lóbulos inferiores. Enfisema paraseptal leve y trazas de enfisema centroacinar. Discreto aumento de grosor de las paredes bronquiales y algunas imágenes de impactación mucosa de via aérea periférica, posiblemente en relación a hábito tabáquico. Corazón de tamaño normal. Pericardio fino. No se identifican adenopatías mediastínicas. No se observa nódulos pulmonares sospechosos Anastomosis esófago enteral término lateral permeable. Esofago dilatado Nódulos tiroideos, sin cambios. No han aparecido lesiones óseas traumáticas ni destructivas en el esqueleto torácico.

Impresión:
Enfisema paraseptal leve y trazas de enfisema centroacinar. Enfermedad pulmonar intersticial con componente fibrótico con patrón indeterminado, sin variación significativa. Ateromatosis aórtica y de vasos supraaórticos. Nódulos tiroideos.